Tomografía computada de tórax

Descripción de hallazgos:
Árbol traqueo-bronquial principal permeable. Persistencia de neumotórax leve a izquierda, asociado a engrosamiento de la pleura visceral, que posiblemente limita la expansión pulmonar. Derrame pleural izquierdo tabicado, con lóculo posterior de 6 x 9 cm. Condensación del lóbulo inferior izquierdo, predominantemente de segmentos basales, y de la región periférica de la língula, de menor tamaño que examen previo. Existe remisión parcial de los pequeños focos de condensación descritos en el campo pulmonar derecho. Corazón de tamaño normal. Grandes vasos mediastínicos de trayecto y calibre normales. Adenopatías subcarinales sin cambios. Estructura ósea sin alteraciones. Engrosamiento nodular de suprarrenal izquierda, sin cambios.

Impresión:
Derrame pleural residual loculado a izquierda. Leve neumotórax izquierdo, con importante engrosamiento de la pleura visceral. Disminución de focos de condensación pulmonares. Nódulo suprarrenal izquierdo sin cambios.